DESCRIPCIÓN DE HALLAZGOS:
Falta de opacificación de las ramas distales de la arteria pulmonar. Presencia artefacto movimiento los bases lo cual disminuye la calidad del estudio. Defecto de llene parcialmente oclusivo de la rama para lóbulo inferior derecho compatible con trombo de aspecto reciente. Tronco de la arteria pulmonar de 34 mm de diámetro. Cámaras cardiacas de tamaño aumentado, con relación VD/VI > 1. Sin derrame pericárdico. Grandes vasos mediastínicos sin alteraciones. Placas parietales calcificadas en aorta. No se observan linfonodos mediastínicos aumentados de tamaño. Árbol traqueo-bronquial principal permeable. Múltiples áreas en vidrio esmerilado en asociadas a engrosamiento septal liso apical bilateral. Moderado derrame pleural derecho que determina atelectasia pasiva lóbulos inferior y medio. Espondilosis dorsal. Sutura metálica en esternón continuas. Incidentalmente se identifica moderada ascitis. Además vesícula presenta paredes calcificadas.

IMPRESIÓN:
Tromboembolismo pulmonar parcialmente oclusivo rama del lóbulo inferior derecho con signos de sobrecarga derecha. Signos de congestión pulmonar. Cardiomegalia. Derrame pleural derecho moderado. Dilatación de arteria pulmonar. Vesícula en porcelana. Ascitis moderada.